Tomografía computada de tórax

Antecedentes clínicos:
CA renal. Control. Se compara con tomografía de noviembre de 2015.

Descripción de hallazgos:
Las adenopatías hiliares izquierdas no presentan cambios. El nódulo del lóbulo inferior izquierdo central que medía 15 mm, mide 13 mm en este control. Pequeño nódulo en el lóbulo inferior izquierdo de 3 mm sin variaciones. No se observa derrame pleural. Corazón y grandes vasos sin cambios. Estructura ósea sin lesiones.